INFORME DE TC DE TÓRAX

DESCRIPCIÓN DE HALLAZGOS:
Se obtuvo adecuada representación de la aorta torácica y sus ramas. Válvula aórtica bicuspide de tipo I, con engrosamiento y calcificación severa de los velos. Arterias coronarias de origen convencional, permeables en segmentos proximales. Los diámetros de la aorta torácica son: Anillo: 26 mm. Senos: 30 mm. Unión seno tubular: 27 mm. Dilatación difusa de la aorta ascendente tubular que alcanza máximo a nivel del tronco de arteria pulmonar donde mide: 41 mm. Arco aórtico mide 34 mm el arco proximal, y 28 mm en arco distal. Origen convencional de los troncos supraaórticos, que se ven permeable en segmento proximales. No se observan calcificaciones ni placas ateromatosas en la aorta torácica. Aorta descendente de calibre normal (23 mm). En imágenes de abdomen superior se observa tronco celíaco, arteria mesentérica superior y ambas arterias renales permeables, con realce normal de las cortezas renales. No hay contacto directo de estructuras cardio vasculares mayores con la cara posterior del esternón. Tráquea y bronquios principales permeables. Pulmones regularmente insuflados de volumen y arquitectura límites normales. Banda de atelectasia en lóbulo inferior derecho y língula. No hay adenopatías mediastínicas. Pericardio fino y sin derrame.

IMPRESIÓN DIAGNÓSTICA:
Válvula aórtica tricúspide con avanzada esclerosis calcificada valvular. Dilatación de la porción tubular de la aorta ascendente con diámetro máximo 41 mm. Leve dilatación del arco proximal (34 mm ).